Tomografía computada de tórax
Hallazgos: Tráquea y bronquios principales permeables. Tubo traqueal en situación baja, con extremo distal a 12 mm. de la carina. En el lóbulo inferior izquierdo se observan múltiples focos de relleno alveolar asociados a opacidad en vidrio esmerilado. Signos de disminución de volumen del pulmón derecho secundario a severo ascenso diafragmático. Persiste el foco de condensación - atelectasia descrito en el lóbulo inferior derecho. No se observan nódulos sospechosos. Superficies pleurales y pericardio sin alteraciones. Corazón de tamaño normal. Grandes vasos mediastínicos de calibre y trayecto normales. Vía venosa yugular derecha con extremo distal en vena cava superior. No se observan linfonodos mediastínicos mayores a 10 mm. Sonda enteral cursando por esófago con extremo distal en cuerpo gástrico. Esqueleto torácico sin lesiones traumáticas ni destructivas.
Impresión diagnóstica: Focos de condensación - atelectasia en ambos lóbulos inferiores. Ascenso del hemidiafragma derecho que puede estar en el contexto de una parálisis diafragmática.